TOMOGRAFÍA COMPUTADA DE TÓRAX
HALLAZGOS: Árbol traqueobronquial principal permeable. Focos de condensaciones parcheados bilaterales, de distribución predominantemente periféricas, algunos de ellos con morfología redondeada, que comprometen todos los lóbulos pulmonares, de de predominio en lóbulo superior izquierdo y lóbulo medio.. No se identifica derrame pleural ni pericárdico. Corazón de tamaño normal. Grandes vasos mediastínicos de trayecto y calibre normal. Mínima ateromatosis aórtica. No se identifican linfonodos mediastínicos aumentados de tamaño. No se observan lesiones óseas de aspecto sospechoso.
IMPRESIÓN: Múltiples focos de condensaciones parcheados bilaterales, con características consideradas patrón típico para COVID 19. Ateromatosis aórtica.